Informe de TC de tórax

Antecedentes:
Vasculitis de vaso pequeño ANCA (-), seronegativa, hemorragia alveolar difusa en resolución. Se compara con TC de tórax con contraste de hace 15 días.

Hallazgos:
Se ha retirado el tubo endotraqueal. Árbol traqueo-bronquial principal permeable. Se han resuelto completamente las condensaciones y el vidrio esmerilado bilaterales, sólo persisten tenues nódulos centrolobulillares pequeños en vidrio esmerilado bilaterales, con leve predominio a derecha. No han aparecido imágenes de condensación, derrame pleural ni neumotórax. Tampoco se identifican linfonodos mediastínicos ni hiliares mayores 10 mm. Resto del estudio sin cambios.